Tomografía computada de tórax
Descripción de hallazgos: Se explora dirigidamente el territorio de la arteria pulmonar. No se observan defectos de llene tromboembólico en territorio arterial explorado. Ascenso del hemidiafragma derecho, de carácter inespecífico. Tráquea y bronquios de calibre normal. Leve menor compromiso de extenso patrón micronodular visible en estudio previo. No se observa derrame pleural en la actualidad ni atelectasias bibasales. No se han agregado áreas de condensación. Se han hecho evidentes pequeñas imágenes quísticas aéreas periféricas probablemente correspondan a enfisema paraseptal en ambos lóbulos superiores. Corazón de tamaño normal. Aorta de calibre y trayecto normales. Placa ateroma calcificada en cayado. Vena cava superior y tronco vasculares supraaórticos calibres normales. No se han agregado adenopatías mediastínicas. Pared torácica sin alteraciones. No se observa traqueostomía en la actualidad. No se han agregado lesiones óseas. Persisten calcificaciones en segmento visible del sistema excretor renal izquierdo sin cambios. No se observa ascitis en presente estudio.
Impresión: Examen sin evidencia de tromboembolismo pulmonar. Leve menor compromiso de patrón miliar pulmonar bilateral respecto al control previo. No se observa derrame pleural en la actualidad. Ascenso del hemidiafragma derecho. Se ha retirado traqueostomía. Resto del examen sin variación